TC de tórax

Descripción de hallazgos:
Árbol traqueo-bronquial principal permeable. Múltiples áreas de atenuación en vidrio esmerilado difusas, de distribución periféricas y peribroncovasculares bilaterales, con predominio de morfología redondeada, con algunas bandas subpleurales de predominio bibasales. Superficies pleurales y pericardio sin alteraciones. Corazón de tamaño normal. Grandes vasos mediastínicos de calibre normales. No se observan linfonodos mediastínicos aumentado de tamaño. Esqueleto torácico sin lesión de aspecto agresivo. Hígado de forma, tamaño normal con disminución de su densidad de forma difusa, compatible con infiltración grasa.

Impresión diagnóstica:
Hallazgos imagenológicos con patrón típico de neumonía por COVID 19. Esteatosis hepática.